Informe de TC de tórax
Descripción de hallazgos: Examen técnicamente adecuado, con buena opacificación de la arteria pulmonar y sus ramas. No se observan defectos de llene en el árbol arterial pulmonar compatibles con trombos. Tronco de la arteria pulmonar de 29 mm de diámetro. Cámaras cardiacas de tamaño conservado, con relación VD/VI < 1. Grandes vasos mediastínicos sin alteraciones. Ateromatosis calcificada en el arco aórtico. No se observan linfonodos mediastínicos aumentados de tamaño. Superficies pleurales y pericardio sin alteraciones. Árbol traqueo-bronquial principal permeable. Pulmones adecuadamente insuflados, sin imágenes de condensación ni nódulos. Esqueleto torácico sin lesiones traumáticas ni infiltrativas evidentes.
Impresión diagnóstica: Examen sin evidencias de tromboembolismo pulmonar. Ateromatosis en el arco aórtico